Descripción de hallazgos: Árbol traqueo-bronquial principal permeable. No han aparecido nódulos sospechosos. No se identifican focos de condensación, derrame pleural ni neumotórax. Corazón de tamaño normal. Ateromatosis coronaria. Grandes vasos mediastínicos de trayecto y calibre normales. No se observa linfonodos mediastínicos aumentados de tamaño. Esqueleto torácico sin lesiones. Nódulos tiroideos hipodensos bilaterales, sin cambios de tamaño.
Impresión diagnóstica: Examen sin evidencias de diseminación torácica de primario conocido. Nódulos tiroideos sin cambios respecto a estudio previo. Ateromatosis coronaria.